Descripción de hallazgos:
Examen con opacificación suficiente de la arteria pulmonar y sus ramas. Artefacto de movimiento que limita la interpretación de las imágenes. No observo defectos de llene en el árbol arterial pulmonar compatibles con trombos. Tronco de la arteria pulmonar mide 23 mm de diámetro. Cámaras cardíacas de tamaño conservado, con relación VD/VI menor a 1. Aorta de calibre normal, con múltiples placas ateromatosas parcialmente calcificadas. Ateromatosis de los vasos supraaórticos y arterias coronarias. Resto de los vasos mediastínicos sin alteraciones. Discreta calcificación de los velos valvulares aórticos. Catéter venoso subclavio izquierdo con extremo distal insinuado en vena cava inferior. Leve derrame pericárdico. Superficie pleural sin alteraciones. Árbol traqueobronquial principal permeable. Discreto engrosamiento difuso de bronquios segmentarios bilaterales . No observo focos de condensación ni nódulo mayores de 4 mm. Malacia pared basilar y basales. Enfisema pulmonar centroacinar y paraseptal biapical, con pequeñas bullas apicales derechas. Enfisema de la partes blandas de la región cervical inferior y supraclavicular izquierda adyacente a sitio de inserción de catéter vascular. Esqueleto torácico sin lesiones traumáticas ni otro pidas evidente.

Impresión:
Examen sin evidencia de tromboembolismo pulmonar agudo. Engrosamiento bronquial bilateral de aspecto inflamatorio. Leve derrame pericárdico. Atelectasias bibasales. Enfisema pulmonar, con pequeñas bullas apicales derechas. Ateromatosis aórtica, vasos supraaórticos y arterias coronarias. Enfisema de partes blandas cervicales inferiores izquierda, adyacente a sitio de inserción de catéter vascular.